TC DE TÓRAX

DESCRIPCIÓN DE HALLAZGOS:
Tráquea y bronquios permeables, de calibre conservado. Parénquima pulmonar de estructura normal, sin nódulos ni focos de condensación. Superficies pleurales normales. Grandes vasos de trayecto y calibre conservado. Corazón de tamaño normal. Linfonodos mediastínicos e hiliares normales. Placa de ateroma calcificada en la pared aórtica.

IMPRESIÓN:
Examen sin hallazgos significativos.